Hallazgos: Tráquea y bronquios principales permeables. Leve engrosamiento bronquial bilateral, mayor en lóbulos inferiores. No se observan focos de condensación. Banda atelectásica basal derecha. Densidades nodulares centrolobulillares en vidrio esmerilado en los lóbulos inferiores mayores a izquierda, en lóbulo medio y língula, la mayoría con distribución en “árbol en brote”. No se observa derrame pleural ni neumotórax. Placas de ateroma calcificadas parietales aórticas, con dilatación de hasta 41 mm a nivel ascendente, sin cambios. Restantes vasos mediastínicos de calibre y trayecto normales, permeables. Corazón de tamaño normal. Calcificaciones en arterias coronarias. Leve derrame pericárdico, sin cambios. Las adenopatías descritas previamente a nivel supraclavicular, cervical inferior, mediastínico y axilar han disminuido de tamaño, las de mayor tamaño se encuentran a nivel subcarinal, hasta 24 mm (previamente medían 33 mm). Las adenopatías paraesofágicas, retrocrurales y paracardiacas persisten de similar tamaño. Fracturas costales izquierdas antiguas, sin cambios.
Impresión: Control LL crónica, con disminución del tamaño de gran parte de las adenopatías previamente descritas. Signos de bronquiolitis infecciosa. Leve derrame pericárdico sin cambios. Ateromatosis cálcica aórtica y de arterias coronarias. Leve dilatación de la aorta ascendente, sin cambios.